Informe de TC de tórax
Descripción de hallazgos: Arteria pulmonar permeable, de calibre normal, mide 25 mm a nivel del tronco, adecuadamente contrastada. No se observan defectos de llene sugerentes de tromboembolismo pulmonar. Aorta de calibre normal. Corazón de tamaño normal, No se observa derrame pericardico. No se observan adenopatías mediastínicas. Tráquea y bronquios principales permeables. Atelectasia de segmentos basales posterior y lateral del lóbulo inferior izquierdo asociado a leve derrame pleural ipsilateral. Atelectasias subsegmentarias basales derechas.
Impresión: Examen negativo para tromboembolismo pulmonar. Atelectasias bibasales asociado a leve derrame pleural izquierdo.